Hallazgos:
Árbol traqueobronquial principal permeable. Secreciones en la tráquea distal que se modifican con la tos. Hemotórax derecho, asociado a leve neumotórax y componente intracisural. Tubo de drenaje pleural percutáneo en la cisura menor, con extremo distal contactando el pericardio. Se observa contenido denso endoluminal en el extremo distal del tubo. Atelectasia pasiva parcial de los segmentos basales del LID. Pequeño focos de relleno alveolar en el segmento basal lateral del LII. Retículo y algunos septos engrosados de distribución periférica y predominio hacia los ápices y base izquierda, sin cambios con respecto a examen previo. Pericardio sin alteraciones. Corazón de tamaño normal. Grandes vasos mediastínicos de calibre y trayecto normales, permeables. Adenopatía yugular inferior izquierda de 28 mm, heterogénea, no presente en estudio previo. No se observan linfonodos mediastínicos aumentados de tamaño. Catéter venoso yugular izquierdo con extremo distal en vena subclavia izquierda. Catéter venoso central de origen periférico tipo picc line izquierdo con extremo distal en vena cava superior. Sonda enteral con extremo distal en estómago. Esqueleto toráxico sin lesiones traumáticas ni destructivas evidentes.

Impresión:
Hemotórax derecho, asociado a leve neumotórax ipsilateral. Pequeños focos de relleno alveolar en el LII, que pueden estar en el contexto de patología infamatoria-infecciosa. Adenopatía cervical baja izquierda de aspecto neoplásico, en el contexto sugiere un implante de primario conocido. Leve compromiso pulmonar intersticial, estable.